TC DE TÓRAX
HALLAZGOS: Árbol traqueo-bronquial principal permeable. Pulmones sin imágenes de condensación. Persisten los nódulos pulmonares en todos los lóbulos, algunos han disminuido de tamaño y otros han aumentado, sin nuevos nódulos. A modo de ejemplo, el nódulo de mayor tamaño ubicado en segmento basal posterior del lóbulo inferior izquierdo ha disminuido de tamaño, mide 21 mm (previamente medía 26 mm). Por otra parte, el nódulo ubicado en el segmento basal anteromedial del lóbulo inferior derecho que previamente medía 13 mm, actualmente mide 22 mm. Superficies pleurales y pericardio sin alteraciones. Corazón de tamaño normal. No se identifican linfonodos mediastínicos mayores 10 mm. Tronco de la arteria pulmonar aumentado de tamaño, mide 32 mm, en estudio previo de calibre normal. Resto de los grandes vasos mediastínicos sin alteraciones. Calcificaciones parietales aisladas en arco aórtico. Esqueleto torácico sin lesiones son de aspecto agresivo.
IMPRESIÓN DIAGNÓSTICA: Control de nódulos pulmonares, con evolución variable, algunos de ellos de menor tamaño y otros más grandes. Dilatación del tronco de la arteria pulmonar.